TC de tórax

Hallazgos:
Tubo endotraqueal en posición adecuada. Catéter yugular derecho en vena cava superior. Llínea venosa yugular izquierda con su extremo distal insinuándose en vena cava superior. Sonda transesofágica avanzada hasta abdomen. Foco de condensación en ambos lóbulos inferiores, con componente atelectásico. Escasas imágenes de septos interlobulillares engrosados en el parénquima adyacente Enfisema paraseptal leve en lóbulos superiores. Zonas de atenuación en vidrio esmerilado en ambos pulmones, de difícil interpretación (puede corresponder sólo a hipoinsuflación pulmonar). Secreciones mucosas en bronquios de los lóbulos inferiores y bronquio del lóbulo medio. Derrame pleural bilateral de leve cuantía. Grandes vasos mediastínicos de trayecto y calibre normales. Placas calcificadas y no calcificadas en las paredes aórticas. No se observan defectos de llene sugerentes de trombo en arterias pulmonares. Dilatación de cámaras cardíacas izquierdas.